HALLAZGOS:
Tráquea y bronquios fuentes permeables. Grandes vasos mediastínicos de calibre y trayecto conservado. Granuloma calcificado derecho. Pequeño nódulo de 3 mm sólido en segmento lateral del lóbulo medio. Bandas atelectásicas-cicatriciales en lóbulo superior superior izquierdo. Superficies pleurales normales. Corazón de tamaño normal. Pericardio sin alteraciones. No se observan linfonodos mediastínicos aumentados de tamaño. Calcificaciones parietales a nivel del arco aórtico y aorta descendente. Cifoescoliosis dorsal. En cortes abdominales altos destacan lesiones hipodensas sugerentes de quiste hepático. Colelitiasis.

IMPRESIÓN DIAGNÓSTICA:
Pequeño nódulo pulmonar derecho de naturaleza indeterminada. Colelitiasis.